TC de tórax

Hallazgos:
Árbol tráqueo-bronquial principal permeable. Grandes vasos mediastínicos de trayecto y calibre normal. El tronco de la arteria pulmonar mide 20 mm. Corazón de tamaño normal. Pulmones bien insuflados. En el lóbulo medio y en el LID se identifican pequeños focos de condensación en vidrio esmerilado con base pleural, el de mayor tamaño mide 2 cm en su eje mayor. No se observa derrame pleural ni neumotórax. No se observa linfonodos mediastínicos aumentados de tamaño.

Impresión:
No se observan hallazgos sugerentes de un proceso neoplásico en el tórax. Focos de condensación periféricos del lóbulo medio y basales derechos que probablemente corresponden a focos inflamatorios. Se sugiere controlar.